Hallazgos:
Adecuada opacificación de la arteria pulmonar y sus ramas. Tronco del la arteria pulmonar de calibre normal. No se observan defectos de llenado intraluminal. Relación VD/VI menor a 1. Árbol tráqueo-bronquial principal permeable. Aorta de trayecto y calibre conservado. Pulmones bien insuflados, sin sombras de condensación ni nódulos. Finas bandas atelectasicas en ambos lobulos inferiores. No se observa derrame pleural. No se observa linfonodos mediastínicos aumentados de tamaño. Corazón de tamaño normal.

Impresión diagnóstica:
Examen negativo para tromboembolismo pulmonar.